Hallazgos:
Adecuada opacificación de la arteria pulmonar y sus principales ramas. No se identifican defectos de llenado que sugieran tromboembolismo. Tronco de la arteria pulmonar de calibre normal. Restantes grandes vasos del mediastino de calibre conservado. Ateromatosis aórtica. Corazón de tamaño normal. Relación VD / VI menor a 1. Pulmones poco insuflados. No se observan focos de condensación ni nódulos de aspecto sospechoso. Mínimo enfisema paraseptal. No se observa derrame pleural ni pericárdico. Linfonodos de mediastino de tamaño normal. Incidentalmente se aprecia un quiste simple renal izquierdo de 22 mm. Artrosis glenohumeral bilateral.

Impresión:
Examen sin evidencias de tromboembolismo pulmonar. Mínimo enfisema paraseptal. Ateromatosis aórtica.